HALLAZGOS:
Tráquea y bronquios principales permeables. Mínimo enfisema pulmonar. Nódulo de 6 mm en LID. En ambos campos se ve pequeños nódulos subpleurales de menos de 4 mm. Escasos focos de impactación mucosa bronquial y bronquiolar. Aumento de tamaño de ganglios mediastínicos en la región para traqueal inferior, sub aórtica, y ambos hilios pulmonares. Mínimo derrame pericárdico, corazón de tamaño normal. Grandes vasos del mediastino sin alteraciones significativas. Superficies pleurales normales, sin derrame pleural.

IMPRESIÓN DIAGNÓSTICA:
Adenopatías mediastínicas e hiliares. Nódulos pulmonares de naturaleza indeterminada. Mínimo enfisema.